TC de tórax
Descripción de hallazgos: Árbol tráqueo bronquial principal permeable. No se observa imágenes de condensación. Nódulo poligonal de tres mm en el segmento basal posterior del lóbulo inferior derecho (imagen 291). No se observa nódulos sospechosos. Superficies pleurales y pericardio sin alteraciones. Corazón de tamaño normal. Grandes vasos mediastínicos de trayecto y calibre normales. Tronco de la arteria pulmonar de 24 mm de diámetro. Algunas várices adyacentes del esófago distal. No se observa linfonodos mediastínicos de tamaño aumentado. Esqueleto torácico sin lesiones destructivas. Secuelas de fracturas costales anteriores derechas. Hernia hiatal por deslizamiento. Aumento de tamaño del tejido mamario en forma bilateral, posiblemente en contexto de daño hepático crónico.